HALLAZGOS:
Vía aérea principal permeable. No se observan imágenes de condensación. La densidad parénquima pulmonar es levemente heterogénea, lo que se acentúa al adquirir en espiración, lo que sugiere atrapamiento aéreo. No se identifican nódulos pulmonares sospechosos. Pericardio sin alteraciones. No se observa derrame pleural. Grandes vasos mediastínicos de calibre conservado. Placas de ateroma aórticos. Corazón de tamaño normal. Calcificaciones en vasos coronarios. No se observan adenopatías mediastínicas ni axilares. Nódulos tiroideos. Esqueleto torácico sin lesiones destructivas o infiltrativas evidentes. Flujo filiforme en segmentos visibles de la vena yugular izquierda.

IMPRESIÓN:
Examen sin hallazgos de diseminación en el tórax. Ateromatosis aorto coronaria.